Informe de TC de tórax
Descripción de hallazgos: Vía aérea central permeable. No se observa focos de condensación. Fenómenos atelectásicos en el lóbulo inferior izquierdo. Los dos nódulos sólidos pulmonares previamente descritos en el segmento ápico-posterior del lóbulo superior izquierdo han aumentado levemente de tamaño, el mayor actualmente mide 11 mm (previo 9) y el otro mide 8 mm (previamente 7 mm). El nódulo del LII no es evaluable por atelectasia. Imágenes quísticas pulmonares bilaterales sin cambios. Leve derrame pleural y elevación del hemidiafragma izquierdo, no presentes en estudio previo. Grandes vasos mediastínicos de calibre conservado, con algunas placas de ateroma parietales aórticas. Corazón de tamaño normal. Finas calcificaciones en plano valvular aórtico. Linfonodos mediastínicos de tamaño normal. Catéter reservorio en pared torácica anterior izquierda con extremo en tronco venoso braquiocefálico izquierdo, el que se encuentra disminuido de calibre y sin representación tras la administración de medio de contraste, al igual que parte de la vena subclavia y yugular izquierdas. Focos de esclerosis vertebrales previamente descritos, sin cambios. Leve disminución de altura de la plataforma superior del cuerpo vertebral L1.
Impresión: Nódulos pulmonares izquierdos, de mayor tamaño que en estudio previo. Ateromatosis cálcica aórtica. Signos de trombosis venosa crónica yugular interna, subclavia y braquiocefálica izquierda, sin cambios. Aparición de leve derrame pleural y elevación del hemidiafragma izquierdo, sugerente de parálisis diafragmática.